Descripción de hallazgos:
Tráquea y bronquios principales permeables. Grandes vasos mediastínicos de trayecto y calibre normales. Placas calcificadas en las paredes aórticas. Linfonodos paratraqueales levemente aumentados de tamaño. Corazón de tamaño normal. Gruesas calcificaciones en el plano de la válvula aórtica. Nódulo sólido de 3 mm de diámetro en LSD (imagen 47).

Impresión:
Nódulo pulmonar sólido de naturaleza indeterminada. Calcificaciones en el plano de la válvula aórtica. Ateromatosis cálcica aórtica.